TC de tórax

Hallazgos:
Tráquea y bronquios principales permeables. Pulmones bien insuflados, sin imágenes de condensación ni nódulos sospechosos. Nódulo calcificado de 2 mm en segmento superior del lóbulo inferior izquierdo (imagen 124), benigno. Superficies pleurales y pericardio sin alteraciones. Corazón de tamaño normal. Grandes vasos mediastínicos de trayecto y calibre normal. No se observa linfonodos mediastínicos mayores de 10 mm. Esqueleto torácico sin lesiones traumáticas ni destructivas evidentes. Pequeña hernia diafragmática posterior izquierda con protrusión de tejido adiposo.

Impresión:
Examen sin evidencia de metástasis de primario conocido.